HALLAZGOS: Respecto a estudio previo persiste el contenido hemático tanto del saco pericárdico como del tejido adiposo mediastínico, de similar cuantía, sin conformar una colección delimitada. Persiste el derrame pleural bilateral, sin variación significativa en su cantidad, con material denso en la cavidad pleural izquierda indicativo de contenido hemático. No ha variado la posición del tubo traqueal derecho. Vía venosa central yugular derecha con extremo distal insinuado en la aurícula derecha. Calcificaciones del arco aórtico. Corazón de tamaño normal. Disminución difusa de la densidad de la sangre compatible con anemia severa. Tráquea y bronquios principales permeables, condensación atelectásica de ambos lóbulos inferiores mayor a izquierda. Mínimo neumotórax derecho. Edema difuso de las partes blandas de la pared torácica.
IMPRESIÓN: Derrame pleural bilateral mayor a izquierda Infiltración por material hemático del tejido adiposo mediastínico y derrame pericárdico de carácter hemático, sin variación. Condensación atelectásica de ambos lóbulos inferiores. Mínimo neumotórax derecho.